Descripción de hallazgos: Tubo traqueal bien posicionado. Bronquios principales permeables, existe engrosamiento difuso de las paredes bronquiales más evidentes en los lóbulos inferiores. Atelectasia cicatricial parcial de lóbulo superior derecho y lóbulo medio. En el lóbulo superior derecho hay bronquiectasias quísticas e imágenes de impactación mucosa distal. Pequeñas opacidades de relleno alveolar periféricas en el lóbulo inferior derecho y lóbulo medio. Derrame pleural bibasal de leve cuantía. Vía venosa yugular derecha con extremo distal en vena cava superior, donde se presencia infiltración hemática en los tejidos blandos que rodean la confluencia yugulo-subclavia derecha, probablemente en relación al procedimiento. Calcificación moderada de la válvula aórtica, el arco y el segmento descendente de la aorta torácica. Corazón levemente aumentado de tamaño, discreto engrosamiento y pequeñas calcificaciones del pericardio. Sonda enteral por esófago torácico con extremo distal dirigido hacia el abdomen. La imagen del abdomen superior muestra presencia de neumoperitoneo en hipocondrio derecho en el contexto post quirúrgico reciente. Numerosos ganglios mediastínicos de menos de 10 mm con calcificación parcial.
Impresión: Atelectasias cicatricial parcial del lóbulo superior derecho y lóbulo medio, asociado a bronquiectasias y fenómenos de impactación mucosa bronquiolar. Cambios de alteración difusa de la vía aérea. Leve derrame pleural bilateral. Hematoma entorno a la confluencia yugulosubclavia derecha en relación a procedimiento reciente. Ganglios mediastínicos parcialmente calcificados, sugerentes de una enfermedad granulomatosa antigua. Moderada cardiomegalia. Leve calcificación pericárdica.